HALLAZGOS:
Árbol tráqueo-bronquial principal permeable. Presencia de pequeño traqueocele ubicado en la región dorsal del tercio medio de la traquea. Grandes vasos mediastínicos de trayecto y calibre normal. Se observan defectos de llene en arterias segmentarias y subsegmentarias de los segmentos basales de los lóbulos inferiores y lobulo superior derecho. . Corazón de tamaño normal. Relación VD/Vi menor a 1. No se observa desviación del septo interventricular. Pulmones bien insuflados. En la lingula y lóbulo inferior izquierdo se observan dos pequeños focos de condensación. No se observa derrame pleural. No se observa linfonodos mediastínicos aumentados de tamaño. Hernia hiatal gigante, con presencia de antro gástrico ascendido, duodeno y tejido adiposo.

IMPRESIÓN DIAGNÓSTICA:
Tromboembolismo pulmonar segmentario sin signos sugerentes de sobrecarga del VD. Hernia hiatal gigante con presencia de vólvulo gástrico mesenteroaxial. Pequeño focos de condensación en base pulmonar izquierda.